Informe de TC de tórax

Hallazgos:
Tubo traqueal situado a 16 mm de la carina. Secreciones en tráquea, bronquios principales, lobares y segmentarios, con tapones mucosos en bronquios segmentarios y subsegmentarios de segmentos basales posteriores asociado a la presencia de opacidades nodulares en vidrio esmerilado. Signos de segmentectomía parcial apical derecha. Persiste lesión cavitada, con condensación adyacente que se observaba en estudios previos de leve menor tamaño. Tubo de drenaje pleural en la región apical derecha en relación a la zona quirúrgica y a la imagen cavitada descrita. Regresión de atelectasia del lóbulo inferior izquierdo. Enfisema pulmonar sin cambios. Moderado derrame pleural derecho, con tubo de drenaje que ingresa por la región lateral y que se insinúa en el derrame. Persisten áreas de aumento de densidad del derrame, de hasta 37 UH. El derrame ha disminuido en la región apical. Derrame pleural izquierdo de escasa cuantía. Derrame pericárdico leve. Corazón de tamaño normal. Ateromatosis coronaria. Aorta torácica de trayecto y calibre conservado. Aumento de calibre del tronco de la arteria pulmonar, mide 30 mm. Catéter yugular derecho e izquierdo con extremos distales en vena cava superior. No se observan linfonodos mediastínicos aumentados de tamaño. No se observa lesiones óseas traumáticas ni infiltrativas evidentes. Leve enfisema de la pared torácica derecha. Sonda enteral con extremo distal en estomago.

Impresión:
Persistencia de lesión cavitada en la región apical, con menor condensación adyacente Opacidades en vidrio esmerilado basales posteriores bilaterales, pueden tener origen inflamatorio-infeccioso. Cambios quirúrgicos apicales derechos. Moderado derrame pleural derecho con densidad aumentada que corresponde a contenido al menos serohemático. Enfisema pulmonar, sin cambios. Ateromatosis coronaria.